Descripción de hallazgos: Traquea y bronquios permeables. El nódulo del lóbulo medio no presenta cambios. Linfonodo para-cisural izquierdo sin variaciones. No se observan focos de condensación. No se observa derrame pleural. Corazón y grandes vasos del mediastino sin cambios. No se observan adenopatías hiliares o mediastínicas.
Impresión: Pequeño nódulo pulmonar derecho estable al comparar con estudios previos.